INFORME DE TC DE TÓRAX

ANTECEDENTES:
Sospecha de tromboembolismo pulmonar, metástasis de primario pulmonar / mama, sospecha de limitación crónica al flujo aéreo.

HALLAZGOS:
Adecuado contraste de la arteria pulmonar y sus ramas. No se identifica defectos de llene sugerentes de trombos. Tronco arterial pulmonar de calibre normal, mide 28 mm. Aorta torácica de calibre normal. Leve derrame pleural izquierdo y laminar derecho. Linfonodos mediastínicos normales. Corazón de tamaño normal. No se observa derrame pericárdico Pequeña hernia hiatal por deslizamiento. Vía aérea principal permeable, con engrosamiento difuso de las paredes. Algunas bronquiectasias quísticas en el lóbulo inferior derecho. No se observa focos de condensación. Nódulos pulmonares bilaterales sólidos de distribución aleatoria, de distintos tamaños, el mayor en el segmento anterior del lóbulo superior izquierdo de 10 mm. Catéter yugular derecho con extremo distal en vena cava superior. No se observa lesiones óseas infiltrativas. Signos de edema pectoral y mamario derecho, en el tejido mamario derecho presenta morfología algo nodular.

IMPRESIÓN DIAGNÓSTICA:
Sin evidencias de tromboembolismo pulmonar. Leve derrame pleural. Nódulos pulmonares bilaterales sugerentes de implantes secundarios. Edema mamario derecho. Bronquiectasias basales derechas. Hernia hiatal.